Informe de TC de tórax
Descripción de hallazgos: Árbol tráqueo-bronquial principal permeable. Pulmones bien insuflados, sin imágenes de condensación ni nódulos mayores de 4 mm. Opacidades reticulares periféricas de predominio en ambos lóbulos inferiores, asociados a broquiectasias y bronquiolectasias, mayor en base izquierda. No se observa panalización. No se observa derrame pleural. No se observa linfonodos mediastínicos aumentados de tamaño. Grandes vasos mediastínicos de trayecto y calibre normal. El tronco de la arteria pulmonar mide 18 mm. Corazón de tamaño normal. Gran hernia hiatal paraesofágica, con ascenso de mesenterio, con presencia de líquido en su interior y engrosamiento difuso, nodular. Las estructuras vasculares en su interior tienen un trayecto habitual, sin evidencias de torsión, mide 61 x 122 x 108 mm.
Impresión: Signos de enfermedad pulmonar intersticial difusa con algunos elementos de fibrosis, no característicos de UIP. Gran hernia hiatal paraesofágica con ascenso de mesenterio, con signos de carcinomatosis.